Hallazgos:
Árbol traqueo bronquial principal permeable. No observo focos de condensación. En el segmento basal lateral del lóbulo inferior derecho se observa pequeño nódulo de 4 mm (imagen 185). Corazón de tamaño normal. No observo derrame pleural ni pericárdico. Grandes vasos mediastínicos de calibre y trayecto normal. Placas de ateromas calcificadas aórticas. No observo linfonodos mediastínicos aumentados de tamaño. Esqueleto torácico sin lesiones infiltrativas ni traumática evidentes. Hígado de forma y tamaño normal, con pequeñas lesiones hipodensas de aspecto quístico de hasta 16 mm.

Impresión diagnóstica:
Sin evidencias de enfermedad pulmonar intersticial. Pequeño nódulo pulmonar derecho, de naturaleza indeterminada. Ateromatosis aórtica.